Informe de TC de tórax

Descripción de hallazgos:
Aorta torácica de calibre normal. Calcificación moderada de aorta ascendente, arco y aorta descendente. Troncos supraaórticos con secuencia de origen convencional, permeables, tortuosos. No observo disección, úlcera penetrante ni hematoma intramural. Sutura de alambre del esternón con consolidación ósea madura. Cambios postquirúrgicos con material lineal adyacente al arco aórtico. No hay adenopatías hiliares ni mediastínicas. Arteria pulmonar de calibre normal. Tráquea y bronquios principales permeables, pulmones hiperinsuflados, con moderado a severo enfisema de predominio en lóbulos superiores. Calcificación severa de las arterias coronarias. Hernia diafragmática posteromedial izquierda con contenido adiposo, no complicada.

Impresión:
Ateromatosis de la aorta torácica, y las arterias coronarias.